Tomografía computada de tórax
Antecedentes: CA de colon.
Descripción de hallazgos: Tráquea y bronquios principales permeables. Estructuras vasculares mediastínicas de trayecto y calibre normales. Pequeña placa calcificada en el arco aórtico. No se observa linfonodos mediastínicos aumentados de tamaño. Corazón de tamaño normal. Pericardio fino. No se observan nódulos pulmonares sospechosos. Discreto aumento de tamaño de la glándula tiroidea, con imagen nodular de 11 mm en el istmo.
Impresión diagnóstica: Sin evidencia de diseminación intratorácica de su enfermedad de base. Pequeño nódulo tiroideo.